Hallazgos:
Árbol traqueo-bronquial principal permeable. No se observa imágenes de condensación ni nódulos sospechosos. Finas bandas atelectásicas bibasales. Pequeño nódulo pericisural derecho de 2 mm, con aspecto de linofonodo intrapulmonar (imagen 127). Leve engrosamiento pleuroparenquimatoso apical bilateral, de aspecto cicatricial. Superficies pleurales y pericardio sin alteraciones. Corazón de tamaño normal. Grandes vasos mediastínicos de trayecto y calibre normales. Placas calcificadas en la pared del arco aórtico y origen de subclavia izquierda. No se observan linfonodos mediastínicos aumentados de tamaño. Pequeña hernia de Bochdalek izquierda no complicada. Tiroides de tamaño normal, con calcificación izquierda de 5 mm y nódulo hipodenso derecho de 5 mm. No se observa lesiones óseas de aspecto agresivo. Cambios degenerativos multisegmentarios de la columna dorsal.

Impresión diagnóstica:
Sin evidencia de diseminación torácica. Ateromatosis aórtica y de troncos supraaórticos. Pequeño nódulo y calcificación tiroideos.